TC de tórax
Hallazgos: El examen confirma un derrame pleural derecho, de moderada cuantía con un espesor de hasta 4 cm hacia el receso costofrénico, asociado a engrosamiento circunferencial difuso de la pleura, sin evidencia de nódulos pleurales a este método, y con presencia de algunas burbujas de gas en situación no dependiente. A izquierda no se observa derrame pleural ni neumotórax. El derrame descrito determina atelectasia pasiva compresiva, especialmente de los segmentos basales del lóbulo inferior derecho, no se observa áreas tumefactas en el pulmón atelectásico, así como masas pulmonares en el resto del parénquima pulmonar. Leve aumento de la densidad en vidrio esmerilado, en la región central del lóbulo superior izquierdo, podría traducir edema. Aorta y arteria pulmonar de calibres normales. Corazón de tamaño normal. No observo derrame pericárdico. Adenopatías mediastínicas paratraqueales superiores y subcarinales, también hay algunas adenopatías en el hilio pulmonar izquierdo. Las imágenes disponibles del abdomen superior muestran cálculo vesicular.
Impresión diagnóstica: Derrame pleural derecho, las características de realce pleural asociado sugiere un empiema. Adenopatías mediastínicas. Signos de edema intersticial evidentes en el lóbulo superior izquierdo. Colelitiasis.